INFORME DE TC DE TÓRAX
HALLAZGOS: Árbol traqueo-bronquial principal permeable. Pulmones adecuadamente insuflados, sin imágenes de condensación. Pequeño nódulo de 3 mm en la periferia del segmento basal anteromedial del lóbulo inferior izquierdo, adyacente a la cisura (imagen 94). No se observa derrame pleural. Defectos de llene hipodensos y centrales, compatibles con trombos agudos, en la arteria pulmonar izquierda a nivel de la bifurcación, con extensión a la rama lobar superior y a la rama interlobar, con compromiso de la rama segmentaria basal anteromedial. También hay compromiso de la rama para el segmento apical del lóbulo superior derecho, de las ramas de los segmentos basales y de la rama segmentaria superior del lóbulo inferior derecho. Grandes vasos mediastínicos de trayecto y calibre normales. Tronco de la arteria pulmonar de 24 mm de diámetro. Cámaras cardiacas de tamaño conservado, con relación VD/VI < 1. Pericardio sin alteraciones. No se observan linfonodos mediastínicos aumentados de tamaño. Esqueleto torácico sin lesiones traumáticas ni infiltrativas evidentes.
IMPRESIÓN DIAGNÓSTICA: Tromboembolismo pulmonar agudo multisegmentario bilateral, sin signos de sobrecarga ventricular derecha. Pequeño nódulo pulmonar de naturaleza indeterminada. NOTA: Se notifica en forma verbal de los hallazgos, vía telefónica, a la Dra. [NOMBRE] a las 14:50 del 19-01-2016.